TC de tórax

Hallazgos:
Árbol tráqueo-bronquial principal permeable. Bronquiectasias de lóbulos inferiores de predominio en los segmentos basales. Cambios cicatriciales en el LSD asociado a bronquiectasias. Grandes vasos mediastínicos de trayecto y calibre normal. Aorta ascendente de 31mm, descendente de 24mm y tronco arteria pulmonar de 29 mm de diámetro. Calcificaciones parietales aórticas y de sus ramas principales. Trayecto elongado de arteria subclavia derecha que se traduce en opacidad apical derecha. Pulmones con tenue patrón en mosaico, opacidades lineares residuales apicales derechas y bibasales, sin imágenes de condensación ni nódulos. No se observa derrame pleural. No se observa linfonodos mediastínicos aumentados de tamaño. Corazón de tamaño normal. En pared abdominal se observa gran hernia de linea media que contiene hígado y colon sin signos de complicación. Adyacente y en plano más caudal se observa hernia paramediana con contenido de colon que no se logra observar en totalidad por este estudio.

Impresión:
Bronquiectasias de predominio en lóbulos inferiores. Hallazgos sugerentes de bronquiolitis obliterativa. Hernias de pared abdominal no complicada.